TC de tórax
Hallazgos: Válvula aortica bicuspide con fusion de velos coronarios, los que presentan una gruesa calcificacion que se extiende hasta el aspecto más craneal del anillo mitral y mide 37 x 7 mm., dicho velo presenta movilidad reducida en sístole y prolapsa en diástole. La raiz aortica es marcadamente asimetrica por dilatación de seno no coronariano. Medidas aorta: Segmento Medida (mm) Anillo valvular 29 x 28 Sinusal 36,6 x 43,7 Unión sinotubular 32,9 x 33,5 Ascendente 32 x 34 Arco 25 Descendente 22 Arco aortico a izquierda con secuencia convencional del origen de los troncos. Aorta descendente de calibre y trayecto normal. No hay evidencia de disección o hematoma mural. El tronco de arteria pulmonar y sus ramas son de calibre normal y no muestran defectos de llene sugerentes de trombosis. El tronco de la arteria pulmonar mide 25mm de diámetro. Corazón de tamaño normal, con relación ventrículo derecho/ventrículo izquierdo < a 1. Linfonodos mediastínicos de tamaño normal. Superficies pleurales y pericardio sin alteraciones. Árbol traqueo-bronquial principal permeable. Pulmones adecuadamente insuflados, sin imágenes de condensación ni nódulos. Esqueleto torácico sin lesiones de aspecto agresivo.
Impresión diagnóstica: Válvula aortica bicúspide asociada a dilatación asimétrica de la porción sinusal de la raíz. Gruesa calcificacion desde velo coronariano hacia la fibrosa mitroaortica.